TOMOGRAFÍA COMPUTADA DE TÓRAX

ANTECEDENTES:
Obs enfermedad pulmonar intersticial.

DESCRIPCIÓN DE HALLAZGOS:
Tráquea y bronquios permeables. Leve dilatación bronquial cilíndrica en segmento basal de los lóbulos inferiores. Banda atelectásica basal izquierda. No se identifican focos de condensación o nódulos mayores de 4 mm. Superficies pleurales normales. Aorta torácica y arteria pulmonar de calibre conservado. Algunas placas de calcio en la pared aórtica y en el territorio coronario. Corazón de tamaño normal. Linfonodos hiliares y mediastínicos de tamaño normal. Tiroidea aumentada de volumen en el lóbulo izquierdo. Estructura ósea sin lesiones destructivas o infiltrativas.

IMPRESIÓN:
Examen sin hallazgos sugerentes de enfermedad pulmonar intersticial. Leves bronquiectasias cilíndricas basales bilaterales. Aterosclerosis aórtica y coronaria.